TC de tórax
Descripción de hallazgos: Examen con artefacto de movimiento respiratorio. Árbol traqueo-bronquial principal permeable. Traqueotomía a 50 mm de la carina ingresando por el aspecto posterolateral izquierdo de la tráquea cervical. Han disminuido los focos de condensación que comprometen los lóbulos inferiores. Atelectasias bibasales. Leve derrame pleural bilateral, de menor cuantía que en examen previo. Pericardio sin alteraciones. Corazón aumentado de tamaño, principalmente a expensas de la aurícula izquierda. Ateromatosis de arterias coronarias. Neumomediastino anterior, no visible en estudio previo. Grandes vasos mediastínicos de trayecto y calibre normales. Ateromatosis cálcica de aorta torácica. No se observa linfonodos mediastínicos aumentados de tamaño. Catéter venoso central izquierdo con extremo distal en vena cava superior. Sonda enteral avanzada a abdomen. Lesión quística cutánea de la pared torácica posterolateral derecha, parcialmente visualizada. Lóbulo tiroideo derecho aumentado de tamaño, nodular. Fractura consolidada del cuerpo del esternón. Fracturas del cuarto a sexto arcos costales anteriores, descritos en estudio previo. Enfisema de partes blandas de la región cervical inferior izquierda.
Impresión: Neumomediastino, no visible en estudio previo. Disminución de las focos de condensación bilaterales. Leve derrame pleural bilateral, de menor cuantía. Enfisema de partes blandas de la región cervical inferior izquierda. Resto del examen sin variación.